Hallazgos: Árbol tráqueo-bronquial principal permeable. Grandes vasos mediastínicos de trayecto y calibre normal. Numerosos nódulos subpleurales menores a 1 cm, sin cambios. Nódulo de 6 mm en segmento medial de lóbulo medio y nódulo de 5 mm en el lóbulo superior izquierdo sin cambios. No se observa derrame pleural. Discreto aumento de tamaño de linfonodos mediastinicos paratraqueales bilaterales. Uno paratraqueal inferior derecho mide 10 mm en el eje menor (medida 6 mm). Uno precarinal mide 11 mm (medía 8 mm), uno aorto pulmonar mide 7 mm (media 4 mm). Corazón de tamaño normal.
Impresión diagnóstica: Nódulos pulmonares sin cambios respecto a examen previo. Discreto aumento de tamaño de linfonodos mediastinicos.